Hallazgos:
Árbol traqueo-bronquial principal permeable. Vidrio esmerilado perihiliar bilateral, asociado a discreto engrosamiento septal en los lóbulos inferiores. No se observa focos de condensación ni nódulos pulmonares mayores de 4 mm,. No se observa derrame pleural. Leve derrame pericárdico. Cámaras cardíacas de tamaño conservado, con relación VD/ VI menor a 1. Calcificaciones coronarias. Dilatación y defectos de llene centrales en ramas segmentarias para los lóbulos superiores y el lóbulo inferior derecho y subsegmentarios basales izquierdos. Tronco arterial pulmonar de calibre normal. Resto de los grandes vasos mediastínicos de trayecto y calibre normales. Ateromatosis cálcica del arco aórtico y aorta descendente. Linfonodos mediastínicos paratraqueales inferiores y subcarinales de hasta 13 mm Esqueleto torácico sin lesiones traumáticas ni destructivas. Nódulo sólido heterogéneo en el lóbulo tiroideo derecho de 22 mm. Nódulo calcificado de 3 mm a nivel del istmo. Reservorio de quimioterapia en la región pectoral derecha con extremo distal en vena cava superior.

Impresión:
Hallazgos compatibles con tromboembolismo pulmonar agudo bilateral, sin signos de sobrecarga del VD. Signos de edema pulmonar. Leve derrame pericárdico. Nódulo tiroideo derecho. Ateromatosis aortocoronaria.